TOMOGRAFÍA COMPUTADA DE TÓRAX
DESCRIPCIÓN DE HALLAZGOS: La aorta presenta un extenso flap de disección desde la raíz aórtica hasta la bifurcación de la aorta abdominal, con extensión al origen de los troncos supraaórticos. El tronco arterial braquiocefálico nace del lumen verdadero, con extensión del flap de disección hacia ambas carótidas comunes, disminuyendo el lumen de la derecha hasta en un 50% aproximadamente. El lumen falso de la AC común derecha se encuentra permeable y en la izquierda está trombosado. La arteria subclavia izquierda nacen del lumen verdadero. El lumen falso determina disminución de calibre del verdadero hasta en un 90% en la raíz de la aorta y en la aorta descendente torácica distal. La aorta ascendente alcanza un diámetro de hasta 58 mm. En el tórax se identifica al menos tres puntos de reentrada en el flap de disección: en aorta ascendente distal, en el arco distal y en la aorta descendente supradiafragmática. Las arterias coronarias nace del lumen verdadero, la arteria coronaria izquierda de amplitud normal; el segmento proximal de la coronaria derecha impresiona disminuido de calibre, secundario a compresión por el lumen falso de la raíz aórtica. El flap de disección contacta los velos de la válvula aórtica en reposo y se insinúa en la región sinusal y el plano valvular, determinando obstrucción dinámica especialmente del velo no coronariano. Placas de ateroma parcialmente calcificadas parietales aórticas. En el arco aórtico se observa una placa hipodensa ulcerada, que contacta con uno de la puntos de reentrada. El tronco de la arteria pulmonar mide 27 mm de diámetro. Adelgazamiento de la pared de la región apical del VI, con reemplazo adiposo y un aneurisma sacular de aproximadamente 27 mm. No se observa trombos intracavitarios. Calcificaciones coronarias. Esclerosis de la válvula aórtica. Mínima cantidad de líquido pericárdico. Linfonodos mediastínicos de tamaño normal. Superficies pleurales y pericardio sin alteraciones. No se observa derrame pleural. Árbol tráqueo bronquial principal permeable. Pulmones adecuadamente insuflados, sin imágenes de condensación. Pequeño nódulo de poligonal de 2 mm en el segmento anterior de lóbulo superior derecho. No se observa nódulos sospechosos. Bandas parenquimatosas en lóbulo medio y lóbulo inferior derecho. Esqueleto torácico sin lesiones.
IMPRESIÓN DIAGNÓSTICA: Disección aórtica tipo Stanford A, con extensión a los troncos supraaórticos, con las características descritas. Compresión del origen de la arteria CD por el falso lumen aórtico y obstrucción dinámica de la válvula aórtica. Secuela isquémica apical del VI, con aneurisma sacular. Dilatación de aorta ascendente. Ateromatosis aortocoronaria, con placa ateromatosa ulcerada en el arco aórtico.